Descripción de hallazgos:
Árbol traqueo-bronquial principal permeable. Traqueocele posterolateral derecho de 23 mm de diámetro, con contenido aéreo. Pulmones hiperinsuflados, sin imágenes de condensación ni nódulos mayores de 6 mm. Nódulo calcificado de 4 mm del segmento basal posterior del LID. Nódulo subsólido de 5 mm en el segmento basal lateral del LID. Fino engrosamiento intersticial intralobulillar subpleural bibasal de predominio a derecha que no desaparece con el prono. Leve enfisema paraseptal. Superficies pleurales y pericardio sin alteraciones. Corazón de tamaño normal. Grandes vasos mediastínicos de trayecto y calibre normales. Ateromatosis aórtica y de ramas supra aórticas. No se observan linfonodos mediastínicos aumentados de tamaño. Esqueleto torácico sin lesiones traumáticas ni infiltrativas evidentes. Hernia hiatal por deslizamiento con ascenso al tórax del fundus y cuerpo gástricos, los cuales presentan realce parietal habitual. El tejido adiposo circundante no muestra aumento de atenuación.

Impresión:
Hernia hiatal por deslizamiento sin signos que sugieran complicación. Fino engrosamiento intersticial subpleural bibasal que no se modifica con el prono, que puede traducir cambios fibróticos leves. Leve enfisema paraseptal. Ateromatosis aórtica y de ramas supra aórticas.